Descripción de hallazgos: Vía aérea principal permeable. Leve dilatación de bronquios segmentarios y subsegmentarios en el lóbulo inferior derecho, con algunos tapones mucosos. No se observa focos de condensación ni nódulos sospechosos. Banda atelectásica lingular. No se observa derrame pleural. Superficie pleural lisa. Grandes vasos mediastínicos permeables y de calibre normal. Corazón de tamaño normal. No se observa derrame pericárdico. No se observa adenopatías mediastínicas ni hiliares. Pequeña hernia diafragmática posterior izquierda con contenido adiposo. Esqueleto torácico sin lesiones destructivas. Imagen focal hepática hipodensa de 12 mm en el segmento VII, de aspecto quístico.
Impresión diagnóstica: Pequeñas bronquiectasias del lóbulo inferior derecho. Resto sin hallazgos significativos.